Descripción de hallazgos: Vía aérea principal permeable, de calibre conservado. Algunas áreas de enfisema centrolobulillar distribuido en todos los lóbulos pulmonares. Numerosos nódulos pulmonares sólidos bilaterales de hasta 6 mm, y uno de 11 mm en el segmento apico-posterior del lóbulo superior izquierdo. Lesión ovalada mediastínica anterior derecha, con densidad que fluctúa entre 11 y 25 UH, de bordes bien definidos y lisos, que mide 41 x 23 x 45 mm , sin calcificaciones, en intimo contacto con aorta, vena cava superior y aurícula derecha. Realza con el medio de contraste en forma heterogénea, con areas hipodensas que no realzan, sugiriendo una estructura solido quistica. Corazón de tamaño normal. Mínima cantidad de líquido pericárdico. Grandes vasos mediastínicos de calibre y trayecto conservado. Placas de ateroma calcificadas aórticas. No se observan linfonodos mediastínicos aumentados de tamaño. La tiroides presenta varios nódulos hipodensos, de hasta 8 mm. Hernias diafragmáticas posteriores, con contenido adiposo. El riñón izquierdo presenta áreas de adelgazamiento focal de su parénquima, asociado a hidroureteronefrosis, con un diámetro máximo del uréter proximal de 30 mm. El cuerpo vertebral T11 presenta un aumento focal de su densidad, homogéneo, con algunos márgenes que se continúan con las trabéculas, que mide hasta 23 mm de diámetro . Se observan otras imágenes similares, pero de menor tamaño en los cuerpos vertebrales C7 y T2. Acuñamiento vertebral anterior del cuerpo T5. Secuelas de fractura de los arcos posteriores de las costillas 9 a 11 derechas.
Impresión: Nódulos pulmonares de naturaleza indeterminada, el mayor en el lóbulo superior izquierdo. Enfisema centro lobulillar. Masa mediastínica anterior de aspecto solido quistico. Nódulos tiroideos. Hidroureteronefrosis izquierda. Correlacionar con antecedentes clínicos. Imagen esclerótica en el cuerpo vertebral T11, de aspecto no agresivo, que puede corresponder a un foco de exostosis (corresponde a la imagen descrita en la radiografía de tórax por la cual se deriva al paciente).